Descripción de hallazgos:
En el lóbulo derecho de la glándula tiroides se ve una imagen nodular sólida de aproximadamente 3,5 cm. Corazón y vasos mediastino de calibre y trayecto normal, no se reconoce adenopatías mediastínicas. Superficies pleurales y pericardio sin alteración. Tráquea, vía aérea central permeables. Pulmones poco insuflados, finas atelectasias subsegmentarias en ambos lóbulos inferiores, y lóbulo medio. No se reconoce nódulos pulmonares.

Impresión:
Voluminoso nódulo sólido tiroideo, requiere estudio dirigido con ultrasonido. No observo evidencias de diseminación neoplásica intratorácica.